Hallazgos:
Pulmones poco insuflados, de evaluación algo limitada por presencia de artefacto de movimiento respiratorio. Se observa atelectasia pasiva gravitatoria dependiente en ambos lóbulos inferiores. Foco de relleno alveolar mal delimitado, comprometiendo el segmento posterior del lóbulo superior derecho. Arbol tráqueo bronquial principal permeable. Derrame pleural bilateral, de leve cuantía, no se advierte engrosamiento ni realce de la pleura. Aorta torácica de calibre normal, con algunas calcificaciones parietales. Corazón de tamaño normal. No observo alteraciones pericárdicas. Esófago torácico de trayecto normal, con sonda enteral en su interior, hay algunas imágenes lineales con realce en el esófago distal sugerentes de várices. Arteria pulmonar de calibre normal. No observo adenopatías mediastínicas.

Impresión diagnóstica:
Foco de pequeño tamaño de relleno alveolar en el lóbulo superior derecho, más probablemente de origen infeccioso. Leve derrame pleural. Atelectasia pasiva bi basal. Resto del examen sin hallazgos significativos que consignar.